Hallazgos: Árbol traqueo bronquial principal permeable. No se observan focos de condensación. Áreas de retículo intralobulillar de distribución basal y periférica, predominantemente en lóbulo inferior derecho y en menor medida en lóbulo superior derecho, asociado a escasas bronquiolectasias por tracción, que han aumentado en cuantía y distribución respecto a examen previo. No se observa panalización. Tenues opacidades nodulares menores de 4 mm en el lóbulo superior izquierdo. No se observa derrame pleural ni neumotórax. Grandes vasos mediastínicos de calibre y trayecto normales. Corazón de tamaño normal. No se observa derrame pericárdico. No se observan linfonodos mediastínicos aumentados de tamaño. Esqueleto torácico sin lesiones.
Impresión diagnóstica: Signos de enfermedad pulmonar difusa con escasos elementos de fibrosis, que han aumentado respecto a examen previo.